Hallazgos: Aorta torácica permeable, sin imágenes de hematomas ni flap de disección. Destaca engrosamiento parietal concéntrico aórtico difuso, que compromete desde la raíz aórtica hasta la aorta abdominal, extendiéndose hacia los tronco supraaórticos, donde disminuye el calibre de éstos, algo mayor en arteria carótida común izquierda, sin cambios con respecto a último examen de noviembre de 2014. Mínimas calcificaciones parietales en aorta descendente. Medidas de Aorta Torácica: Anillo valvular aórtico: 27 mm. Porción sinusal: 37 mm. Unión sino-tubular: 31 mm. Aorta ascendente: 37 mm. Aorta descendente: 18 mm. Arteria pulmonar permeable y de calibre normal a nivel del tronco, mide 26 mm. La arteria para los segmentos basales del LID presenta signos de suboclusión, sin cambios. Vía aérea principal permeable. Engrosamiento del bronquio intermediario con disminución leve de su calibre, hallazgo que no estaba presente en el estudio anterior. El parénquima presenta opacidades en banda de aspecto cicatricial, ya no se visualizan las imágenes pseudonodulares visualizadas en examen previo. Nódulo pulmonar sólido de 5 mm en segmento basal lateral del LII (imagen 198). Irrigación en el LID por arteria diafragmática inferior. No se observa linfonodos mediastínicos aumentados de tamaño. Corazón de tamaño normal. Pericardio sin alteraciones. Esqueleto torácico sin evidencias de lesión destructiva.
Impresión: Signos de arteritis con compromiso de aorta, troncos supraaórticos y ramas de arteria pulmonar derecha, con estenosis de arteria para segmentos basales del LID, sin cambios significativos al comparar con estudio anterior. Engrosamiento concéntrico de la pared del bronquio intermediario con disminución de calibre a este nivel. Regresión de la opacidades nodulares derechas y aparición de un pequeño nódulo pulmonar basal izquierdo.